Antecedentes clínicos: Neoplasia periampular de reciente diagnóstico. Etapificación.
Hallazgos: Tráquea y bronquios permeables. No se observan focos de condensación o nódulos sospechosos. Bronquiectasias en el segmento superior del lóbulo inferior derecho. Superficies pleurales normales. Aorta torácica y arteria pulmonar de calibre conservado. Corazón de tamaño normal. Linfonodos hiliares y mediastínicos normales. Pequeña hernia hiatal. Estructura ósea sin lesiones destructivas o infiltrativas. Leve retrolistesis de T12.
Impresión: Examen sin hallazgos sugerentes de diseminación en el tórax.